DESCRIPCIÓN DE HALLAZGOS:
Tráquea y grandes bronquios permeables, de calibre normal. Pulmones adecuadamente insuflados, sin imágenes de consolidación ni nódulos sospechosos. Superficies pleurales normales, pericardio sin alteraciones. Corazón y grandes vasos mediastínicos de calibre y trayecto normal, calcificación moderada del arco aórtico y arterias coronarias. Incidentalmente se observa estenosis en origen de la vena pulmonar superior izquierda. No se demostró lesiones óseas sospechosas.

IMPRESIÓN DIAGNÓSTICA:
Sin evidencia de diseminación torácica. Ateromatosis aórtica y coronaria.